Informe de TC de tórax
Descripción de hallazgos: Via aerea central permeable. Engrosamiento septal y del eje broncovascular, asociado a áreas en vidrio esmerilado, parcheada bilateral, predominantemente en ambas bases pulmonares. No observo imágenes de condensación o nódulos pulmonares mayores de 3mm. Leve derrame pleural bilateral, con atelectasia parcial secundaria de ambos lóbulos inferiores. Grandes vasos mediastínicos de trayecto conservado. Moderada dilatación del tronco de la arteria pulmonar, mide 38 mm. Corazón aumentado de tamaño. Pericardio sin alteraciones. Placas de ateroma calcificadas en arco aórtico, arterias coronarias, en el origen de ramas supraaórticas. Riñones de menor tamaño, con atrofia de su parenquima. Lesion hipodensa de aspècto quistico en bazo, que mide 16 mm, asociada a liquido libre adyacente. Severa disminucion de espacio de la articulacion glenohumeral, asociada a esclerosis de la glenoides derecha, quistes subcondrales y leve expansión. Hemangioma de cuerpo vertebral dorsal.
Impresión: Signos de edema pulmonar. Derrame pleural bilateral. Cardiomegalia. Moderada dilatacion del tronco de la arteria pulmonar. Ateroesclerosis de aorta y coronarias. Artrosis de la articulacion glenohumeral derecha con quistes subcondrales y leve expansión. Estudiar en forma dirigida si clinicamente se justifica.